TC de tórax

Hallazgos:
Árbol traqueo-bronquial principal permeable. Pulmones adecuadamente insuflados, sin imágenes de condensación. Nódulo de 5 mm en segmento basal del LII (imagen 55). Otro pequeño de 2 mm en la lingula (imagen 34). Superficies pleurales y pericardio sin alteraciones. Corazón de tamaño normal. Grandes vasos mediastínicos de trayecto y calibre normales. No se observan linfonodos mediastínicos aumentados de tamaño. Hernia hiatal gigante con ascenso del fondo gástrico y parte del cuerpo a la cavidad torácica. Esqueleto torácico sin lesiones traumáticas ni infiltrativas evidentes.

Impresión:
Hernia hiatal gigante. Pequeños nódulos pulmonares inespecíficos.